Tomografía computada de tórax
Hallazgos: Vía aérea principal permeable. No se observa focos de condensación ni nódulos sospechosos. Nódulo poligonal pericisural derecho con características de linfonodo intrapulmonar (imagen 132). Superficies pleurales y pericardio sin alteraciones. Corazón de tamaño normal. Grandes vasos mediastínicos de trayecto y calibre normal. No se observa adenopatías mediastínicas. Disminución de la densidad hepática. Tampoco se identifica lesiones óseas de aspecto agresivo.
Impresión diagnóstica: Sin evidencia de diseminación torácica. Esteatosis hepática.